Informe de TC de tórax

Hallazgos:
Árbol traqueobronquial principal permeable. Pulmones poco insuflados, sin foco de condensación. Atelectasia subsegmentaria en ambos lóbulos inferiores. Nódulos sólidos de 3 mm en el segmento anterior del LSD (imagen 69), de 5 mm en el segmento lateral del LM (imagen 79), de 3 mm en el segmento lateral de la língula (imagen 73) y un nódulo calcificado de 9 mm en el segmento lateral del LM, benigno (imagen 73). Atelectasia parcial del segmento medial del LM, del segmento medial de la língula y atelectasias subsegmentarias en ambos lóbulos inferiores y língula. Corazón aumentado de tamaño. Calcificaciones coronarias. Calcificaciones en válvula mitral y aórtica. Prótesis valvular aórtica. Superficies pleurales y pericardio sin alteraciones. Aorta elongada. Dilatación aneurismática de la aorta ascendente y descendente, miden 51 y 31 mm de diámetro transverso respectivamente. Ateromatosis cálcica aórtica y de vasos supra aórticos. Aumento de calibre del tronco de la arteria pulmonar. No se observan linfonodos mediastínicos aumentados de tamaño. Alambres de cerclaje de esternotomía bien posicionados. Cambios degenerativos en la columna dorsal e incurvación escoliótica en decúbito de convexidad derecha.

Impresión:
No se demostró focos de consolidación parenquimatosa. Nódulos pulmonares subcentimétricos, de naturaleza indeterminada. Pequeñas atelectasias en ambas bases pulmonares. Cardiomegalia, dilatación de la aorta torácica, signos de hipertensión pulmonar. Ateromatosis cálcica aórtica y de vasos supra aórticos.